TC de tórax

Hallazgos:
Defecto de llene parcial rodeado de contraste de rama lobar superior y segmentaria apico posterior izquierda. Arteria pulmonar y resto de sus ramas lobares y segmentarias permeables, de calibre y trayecto conservados, sin imágenes intraluminales sugerentes de trombos. El tronco de la arteria pulmonar presenta calibre dentro de límites normales. Aorta de trayecto y calibre normales Cavidades cardíacas de características habituales. No observo linfonodos mediastinicos aumentados de tamaño. Tráquea y bronquios principales permeables. Pequeña área de de condensación en segmento superior basal derecho. Sin derrame pleural.

Impresión diagnóstica:
Hallazgos descritos compatibles con signos de tromboembolismo pulmonar de rama lobar superior y segmentaria apicoposterior izquierdas. Foco de condensación inespecífico basal superior derecho.